Tomografía computada de tórax

Descripción de hallazgos:
Árbol traqueo-bronquial principal permeable. Foco de relleno alveolar que compromete todos los segmentos basales del lóbulo inferior izquierdo. Densidades y nódulos centrolobulillares en vidrio esmerilado que tienden a confluir en la língula. Leve - Moderado derrame pleural izquierdo, con realce pleural asociado, sin lóculos evidentes. Neumotórax izquierdo de leve cuantía. Pericardio sin alteraciones. Corazón de tamaño normal. Grandes vasos mediastínicos de trayecto y calibre normales. No se observan linfonodos mediastínicos aumentados de tamaño. Tubo pleural ingresando por el quinto espacio intercostal izquierdo con extremo distal adyacente al arco posterior de la octava costilla izquierda. Esqueleto torácico sin lesiones. Leve enfisema de las partes blandas de la pared torácica izquierda.

Impresión:
Extensa condensación del lóbulo inferior y focos de relleno alveolar lingular izquierdos. Considerar causa inflamatoria - infecciosa como primera posibilidad. Neumotórax izquierdo de leve cuantía. Leve a moderado derrame pleural izquierdo, el realce pleural asociado sugiere origen inflamatorio - infeccioso (empiema). Leve enfisema de las partes blandas